Hallazgos:
Tráquea y bronquios principales permeables. Grandes vasos mediastínicos de trayecto y calibre normal. Mínimas placas ateromatosas cálcicas aorticas. No se observa imágenes de condensación ni nódulos pulmonares de aspecto sospechoso. Superficie pleural sin alteraciones. Leve derrame pleural izquierdo. No se observa linfonodos mediastínicos mayores de 10 mm. Corazón de tamaño normal. No se observa derrame pericárdico. Esqueleto torácico sin lesiones infiltrativas ni traumáticas. Cambios degenerativos en la columna dorsal. Nódulo hipodenso en el lóbulo tiroideo derecho.

Impresión diagnóstica:
Leve derrame pleural izquierdo. Ateromatosis aortica. Nódulo tiroideo.